INFORME DE TC DE TÓRAX
DESCRIPCIÓN DE HALLAZGOS: Árbol traqueo-bronquial principal permeable. Engrosamiento bronquial difuso. Retículo subpleural bilateral de distribución predominante periférica sin categórico gradiente cefalocaudal. Se asocian algunas densidades en vidrio esmerilado de similar distribución. Quistes subpleurales, bronquiectasias y bronquiolectasias por tracción. En particular se identifican numerosas bronquiectasias e imágenes quísticas subpleurales agrupadas hacia el aspecto posterior del segmento superior del lóbulo inferior derecho. Pequeño nódulo pulmonar subpleural de 5 mm en segmento basal posterior del lóbulo inferior derecho (imagen 212). Atelectasias subsegmentarias bibasales. No se observa derrame pleural ni pericárdico. Corazón de tamaño normal. Calcificaciones en vasos coronarios. Leve dilatación de la aorta ascendente que alcanza 41 mm. Resto de la aorta torácica de calibre normal. Algunas calcificaciones en el arco aórtico y en troncos vasculares supraaórticos. El tronco de la arteria pulmonar es de 25mm. No se observan linfonodos mediastinicos mayores de 10mm. Linfonodo paraaórtico derecho del ligamento pulmonar de 6 mm y otro hiliar derecho de 9 mm. Esqueleto torácico sin lesiones agresivas evidentes. Esófago torácico contenido líquido y aéreo.
IMPRESIÓN: Nódulo pulmonar subpleural izquierdo, indeterminado. Signos de enfermedad pulmonar intersticial inicial con elementos de fibrosis. Ateromatosis aortica coronaria y de vasos supraaórticos. Leve dilatación de la aorta ascendente .